INFORME DE TC DE TÓRAX
HALLAZGOS: Vía aérea principal permeable. No se observa focos de condensación ni nódulos pulmonares mayores a 4 mm. Engrosamiento pleuropulmonar apical bilateral sin cambios. Leve enfisema pulmonar bilateral de predominio paraseptal. Persisten las opacidades reticulares y en vidrio esmerilado subpleurales bilaterales de predominio basal, sin panalización ni bronquiectasias por tracción y que no han variado significativamente. Superficie pleural y pericardio sin alteraciones. No se identifica derrame pleural. Grandes vasos mediastínicos permeables y de calibre normal. Corazón de tamaño conservado. Engrosamiento parietal ventricular izquierdo, comprometiendo particularmente la región apical y de predominio septal. No se observa linfonodos mediastínicos ni axilares mayores de 10 mm. Linfonodos hiliares derechos de hasta 9 mm, sin cambios significativos. Esqueleto torácico sin lesiones infiltrativas evidentes. Pequeño nódulo tiroideo izquierdo de 5 mm, sin cambios. Leve dilatación esofágica.
IMPRESIÓN: Signos de enfermedad pulmonar intersticial leve y que no ha variado significativamente Leve enfisema pulmonar. Hipertrofia ventricular izquierda. Pequeño nódulo tiroideo izquierdo sin cambios.